Informe de TC de tórax

Hallazgos:
Vía aérea principal permeable. Leve engrosamiento de las paredes de la vía aérea grande. No se observa focos de condensación ni nódulos pulmonares de carácter sospechoso. No se observa derrame pleural. Superficie pleural lisa. Aumento de calibre del tronco arteria pulmonar, mide 33 mm. Calcificaciones parietales aórticas. Corazón de tamaño normal. Calcificaciones coronarias. No se observa derrame pericárdico. Linfonodos mediastínicos de tamaño normal, algunos calcificados. No se observa lesiones óseas destructivas. Cambios degenerativos en la columna vertebral.

Impresión diagnóstica:
Dilatación del tronco de la arteria pulmonar. Ateromatosis aortocoronaria.